Tomografía computada de tórax

Hallazgos:
Examen técnicamente adecuado, con buena opacificación de la arteria pulmonar y sus ramas. Sin embargo con artefactos por movimiento e hipoinsuflación. No se observan defectos de llene en el árbol arterial pulmonar compatibles con trombos. Tronco de la arteria pulmonar de 29 mm de diámetro. Cámaras cardiacas de tamaño conservado, con relación VD/VI < 1. Ateromatosis cálcica aórtica y coronaria. Linfonodos mediastínicos prevasculares, paracardiacos, subaórticos, paratraqueales inferiores derechas, subcarinales derechos, el mayor de ellos paratraqueal derecho de 16 mm, sin cambio con respecto a examen previo. Superficies pleurales y pericardio sin alteraciones. Árbol traqueo-bronquial principal permeable. Leve engrosamiento del intersticio axial bilateral, asociado a discreto engrosamiento septal y a tenue vidrio esmerilado. Atelectasia pasivas de ambos lóbulos inferiores. Moderado derrame pleural bilateral. Pequeña lesiones óseas líticas en los cuerpos vertebrales T10 inespecífica. Nódulo tiroideo izquierdo parcialmente calcificado de 8 mm. Colección hidroaérea en lecho esplénico, con extremo distal de drenaje. Sonda enteral con extremo inferior en estómago.

Impresión:
Examen sin evidencias de tromboembolismo pulmonar. Moderado derrame pleural bilateral. Adenopatías mediastínicas. Nódulo tiroideo izquierdo. Colección en lecho esplénico. Ateromatosis cálcica aórtica y de arterias coronarias.